Informe de TC de tórax
Hallazgos: Examen técnicamente adecuado, con buena opacificación de la arteria pulmonar y sus ramas. Ascenso diafragmático derecho asociado a atelectasia completa del LM y segmentos basales del LID Dudoso defecto de llene sugerente de trombo en la rama de la arteria pulmonar para el segmento basal posterior del LID. Tronco de la arteria pulmonar de 24 mm de diámetro. Cámaras cardiacas de tamaño conservado, con relación VD/VI < 1. Grandes vasos mediastínicos sin alteraciones. Adenopatía aislada periesofágica de 11 mm. Pericardio sin alteraciones. No se observa derrane pleural. Árbol traqueo-bronquial principal permeable. No se observan imágenes de condensación. Nódulo poligonal de contornos mal definidos de 5 mm ubicado en el segmento superior del LII. (Img 140) Esqueleto torácico sin lesiones traumáticas ni infiltrativas evidentes.
Impresión: Signos de tromboembolismo pulmonar agudo. Nódulo pulmonar izquierdo de naturaleza indeterminada.